TC de tórax
Hallazgos: Examen técnicamente adecuado, con buena opacificación de la arteria pulmonar y sus ramas. No se observan defectos de llene en el árbol arterial pulmonar compatibles con trombos. Tronco de la arteria pulmonar de 25 mm de diámetro. Cámaras cardiacas de tamaño conservado, con relación VD/VI < 1. Grandes vasos mediastínicos sin alteraciones. No se observan linfonodos mediastínicos aumentados de tamaño. Superficies pleurales y pericardio sin alteraciones. Árbol traqueo-bronquial principal permeable, con alguna secreciones en tráquea. Traqueostomía con extremo distal a 65 mm de la carina. Pulmones adecuadamente insuflados, sin imágenes de condensación ni nódulos. Atelectasia subsegmentaria basal lateral izquierda. Esqueleto torácico sin lesiones traumáticas ni infiltrativas evidentes. Gastrostomía con balón intragástrico.
Impresión diagnóstica: Examen sin evidencias de tromboembolismo pulmonar. Resto del examen sin hallazgos de significado patológico.